TC de tórax

Descripción de hallazgos:
Árbol traqueo-bronquial principal permeable. No se observa focos de condensación. Nódulo sólido de 5 mm ubicado en el segmento basal lateral del lóbulo inferior izquierdo (imagen 239), de similar tamaño respecto a previo. Superficies pleurales sin alteraciones. Corazón de tamaño normal. No se observa derrame pericárdico. Grandes vasos mediastínicos de trayecto calibre normales. No se observa adenopatías mediastínicas, hiliares ni axilares. Tampoco hay evidencia de lesiones óseas traumáticas ni infiltrativas evidentes.

Impresión:
Nódulo sólido en el lóbulo inferior izquierdo, estable.